TC de tórax

ANTECEDENTES CLINICOS: Ca de colon. Los pequeños nódulos pulmonares pre existentes no han variado de tamaño. Ha aparecido un pequeño nódulo pulmonar menor de 2 mm de diámetro en el segmento anterior del lóbulo superior derecho, otro periférico paracisural de 3 mm de diámetro en el lóbulo medio y otro periférico de 4 mm de diámetro en el segmento basal posterior del lóbulo inferior derecho. Las estructuras vasculares mediastínicas no presentan alteraciones salvo algunas placa cálcicas en las paredes aórticas. No se observa linfonodos mediastínicos aumentados de tamaño.